TOMOGRAFÍA COMPUTADA DE TÓRAX
DESCRIPCIÓN DE HALLAZGOS: Árbol bronquial principal permeable a derecha. En el lóbulo superior izquierdo se observa dilatación bronquial sacular de 33 mm en su eje mayor, ocupado parcialmente por contenido denso. El parénquima pulmonar adyacente se observa de menor atenuación y con vasos de menor calibre. Se observa pequeños nódulos calcificados en la vecindad de la lesión descrita. Pequeño nódulo de 5 mm en el segmento basal lateral del LII (imagen 213) Los grandes vasos mediastínicos son de trayecto y diámetro normales. El mediastino y corazón son de aspecto normal. No se observa adenopatías hiliares ni mediastínicas. No se observa lesiones traumáticas ni destructivas en el esqueleto torácico.
IMPRESIÓN: Broncocele del LSI (atresia bronquial). Pequeño nódulo de naturaleza determinada en el lóbulo inferior izquierdo.